Tomografía computada de tórax
Descripción de hallazgos: Aorta torácica de calibre y trayecto conservados en todos sus segmentos. No se observan dilataciones aneurismáticas ni flaps de disección. Tronco de la arteria pulmonar de 29 mm de diámetro. Corazón aumentado de tamaño, con crecimiento de las cavidades izquierdas, en particular el ventrículo. Linfonodos mediastínicos de tamaño normal. Linfonodos hiliares aumentados de tamaño. Derrame pleural laminar a izquierda. Árbol traqueo-bronquial principal permeable. Opacidades nodulares de 6 y 13 mm en el segmento anterior del lóbulo superior izquierdo. Tenues opacidades bibasales posteriores, en posible contexto de hipoinsuflación. Bandas atelectasicas subsegmentarias en el LSI. No se observan lesiones destructivas
Impresión: Cardiomegalia, con crecimiento a expensas de las cámaras cardiacas. Derrame pleural laminar a izquierda. Opacidades nodulares del lóbulo superior izquierdo, que pueden corresponder a focos inflamatorios. Se sugiere controlar en 3 meses. Bandas atelectásicas subsegmentarias izquierdas. Adenopatías hiliares bilaterales, inespecíficas.